Tomografía computada de tórax

Antecedentes:
Tabaquismo crónico.

Hallazgos:
Tráquea y bronquios permeables. No se observan focos de condensación. Granulomas calcificados bilaterales. Pequeño nódulo de 4 mm en el lóbulo inferior izquierdo (imagen 208). Superficies pleurales normales, sin derrame. Aorta torácica y arteria pulmonar de calibre conservado. Corazón de tamaño normal. No se observan adenopatías hiliares o mediastínicas. Linfonodos cervicales inferiores y axilares normales. Tiroides estructura levemente heterogénea. Estructura ósea sin lesiones destructivas o infiltrativas. En los cortes abdominales se observa una imagen hipodensa de contornos parcialmente definidos en el hilio hepático y en relación con la vía biliar que sugiere evaluar dirigidamente si clínicamente se justifica.

Impresión:
Pequeño nódulo pulmonar izquierdo inespecífico.